TC DE TÓRAX

DESCRIPCIÓN DE HALLAZGOS:
Tráquea y bronquios principales permeables. Engrosamiento bronquial difuso. Masa pulmonar de 3,8 cm de diámetro mayor en el segmento posterior del lóbulo superior derecho, de bordes espiculados, con algunas imágenes de broncograma aéreo, que impresiona respetar el plano cisural pero que determina retracción de la superficie pleural adyacente. Extenso enfisema pulmonar centrolobulillar y paraseptal bilateral, de predominio en lóbulos superiores. Numerosas bulas enfisematosas, las de mayor tamaño de entre 4 y 8 cm en lóbulo medio y ambos lóbulos superiores. Nódulo subpleural de 5 mm en segmento lateral del lóbulo medio (imagen 167). Granulomas calcificados bilaterales No se observan imágenes de condensación. Algunas opacidades reticulares subpleurales y tenue vidrio esmerilado bilateral, posiblemente en contexto de hábito tabáquico. Bronquiectasias quísticas y varicosas en lóbulo inferior derecho y en segmento basal posterior y lateral del lóbulo inferior izquierdo. No se observa derrame pleural. Engrosamiento pleural apical izquierdo, posiblemente cicatricial. Pericardio sin alteraciones. Corazón de tamaño normal. Calcificaciones en vasos coronarios. Grandes vasos mediastínicos de calibre conservado. Placas ateromatosas hipodensas parcialmente calcificadas en aorta y en vasos supraaórticos. Linfonodos hiliares bilaterales de hasta 12 mm. No se observan otros linfonodos mediastínicos mayores 10 mm. Linfonodo paraesofágico de 6 mm. No se identifican lesiones óseas de aspecto infiltrativo evidentes. Fracturas consolidadas en arcos costales posteriores 9°, 10ª, 11ª y 12ª derechos. Cambios degenerativos de la columna vertebral.

IMPRESIÓN DIAGNÓSTICA:
Masa pulmonar en lóbulo superior derecho de aspecto neoplásico, que pudiera corresponder a una lesión primaria pulmonar. Nódulo pulmonar derecho de naturaleza indeterminada. Extenso enfisema pulmonar y bullas enfisematosas. Adenopatías hiliares de naturaleza indeterminada. Bronquiectasias bilaterales. Ateromatosis aortocoronaria y de vasos supraaórticos.